Informe de TC de tórax

Descripción de hallazgos:
Adecuado contraste de arteria pulmonar y ramas principales. No se observa defectos de llene sugerentes de trombos. El tronco de la arteria pulmonar mide aproximadamente 29 mm. Corazón aumentado de tamaño con una relación VD-VI menor de 1 . Extensas calcificaciones en arterias coronarias. Aorta torácica permeable, con extensas placas de ateroma parcialmente calcificadas, de superficie irregular y una de ellas polipoidea en la aorta descendente proximal y un aneurisma en su porción descendente proximal, parcialmente trombosado hacia la periferia, con un diámetro máximo de aproximadamente 70 mm. sin cambios con respecto a estudio de 10 de octubre de 2013. Origen de los troncos supraaórticos permeables, con algunas placas de ateroma parcialmente calcificadas. Linfonodos mediastínicos e hiliares levemente aumentados de tamaño. Pulmón izquierdo disminuido de tamaño, con ascenso del hemidiafragma ipsilateral. Tráquea y bronquios fuentes permeables, con secreciones en el lumen de los bronquios segmentarios del lóbulo inferior izquierdo. Foco de condensación en la periferia del lóbulo inferior derecho. Condensación y atelectasia de gran parte del lóbulo inferior izquierdo. Algunas opacidades en vidrio esmerilado periféricas pulmonares derechas y pequeñas densidades granulares. Leve enfisema centrolobulillar. Leve derrame pleural izquierdo. Signos de cirugía de re-vascularización miocárdica. Alambres de cerclaje esternales, con pequeña fractura de las últimas dos asas. Leve dilatación de la vía biliar intrahepática central. Numerosas imágenes hipodensas renales bilaterales de aspecto quístico, la mayor a izquierda de 60 mm. Calcificaciones pancreáticas. Electrodos epicárdicos. Fracturas costales izquierdas de aspecto antiguo.

Impresión diagnóstica:
Examen sin evidencias de tromboembolismo pulmonar. Aneurisma de la aorta descendente proximal parcialmente trombosado. Cardiomegalia. Ateromatosis cálcica aórtica de troncos supraaórticos y de arterias coronarias, con signos de re-vascularización miocárdica. Condensación basal bilateral . Leve derrame pleural izquierdo.